Informe de TC de tórax

Hallazgos:
Árbol tráqueo-bronquial principal permeable. Se observa un compromiso intersticial bilateral, de predominio apico - basal y anterior, caracterizado por retículo, bronquielectasias por tracción, vidrio esmerilado y pequeños focos de relleno alveolar ya presentes, de leve mayor tamaño. Algunas imágenes de panal de predominio en las regiones basales. Al comparar con estudio previo han aumentado levemente las imágenes de fibrosis. Corazón levemente aumentado de tamaño. Pericardio sin alteraciones. Grandes vasos mediastínicos de trayecto normal. El tronco de la arteria pulmonar ha aumentada de calibre, mide 32 mm de diámetro. La aorta ascendente mide 38 mm. Calcificaciones en arco aórtico, aorta descendente. No se observa linfonodos mediastínicos aumentados de tamaño. Esqueleto torácico sin alteraciones óseas destructivas.

Impresión:
Enfermedad pulmonar intersticial con signos de leve progresión de la fibrosis. Aumento de calibre de la arteria pulmonar.